TC de tórax
Hallazgos: Tráquea y bronquios de calibre normal, permeables. No se identifican nódulos pulmonares sospechosos, ni áreas de condensación. Nódulo triangular de 5 mm lóbulo medio (imagen 216) con características de linfonodo típico. Pequeños granulomas calcificados y linfonodos intrapulmonares no mayor de 2 mm. No hay evidencias de derrame pleural. Corazón de tamaño normal. Arteria pulmonar de calibre conservado. Aorta de calibre y trayecto normales, con placas de ateroma parcialmente calcificadas en las paredes. Placa hipodensa de bordes irregulares en cayado aórtico de 10 mm. Distal a la emergencia de la subclavia izquierda. Troncos vasculares supraaórticos con calibre normal y placa ateroma calcificada las paredes. No se identifican adenopatías en mediastino. Dilatación esofágica leve, con contenido líquido en su interior. Leve ascenso de la unión esofagogástrica. No se identifican lesiones óseas destructivas. Cambios degenerativos de la columna dorsal.
Impresión: Examen sin evidencias de diseminación al tórax. Ateromatosis aórtica y de troncos vasculares supraaórticos con placa de alto riesgo en el cayado aórtico. Pequeña hernia hiatal.